TC de tórax

Hallazgos:
Árbol tráqueo-bronquial principal. Grandes vasos mediastínicos de trayecto y calibre normal. Escasas opacidades lineales subpleurales y en vidrio esmerilado, en los segmentos anteriores de los lóbulos superiores mayores a derecha, no visualizadas previamente. No se observan nódulos pulmonares sospechosos. Nódulo ovalado de 8 mm en la cisura menor, posiblemente linfonodo intrapulmonar, sin cambios. No se observa derrame pleural. No se observan adenopatías mediastínicas. Corazón de tamaño normal. Pequeñas placas aórticas calcificadas. No se observan lesiones óseas destructivas. Aumento de la densidad del tejido adiposo de la raíz del mesenterio, con algunos linfonodos menores de 10 mm. Leve aumento de densidad del tejido adiposo subcutáneo de la pared abdominal y engrosamiento del plano cutáneo, inespecífico.

Impresión:
Los hallazgos descritos en el parénquima pulmonar podrían corresponder a una enfermedad pulmonar intersticial inicial. Se sugiere controlar evolución. Signos sugerentes de paniculitis mesentérica.